Informe de TC de tórax

Hallazgos:
Árbol traqueo bronquial principal permeable. Bronquiectasias centrales quísticas en LSD y cilíndricas bibasales, algunas de estas ocupadas por tapones mucosos. Áreas focales de vidrio esmerilado en segmento superior y basal posterior de LID. Tres nódulos, el primero de 4mm en segmento superior y dos en segmento basal lateral de LID respectivamente. Grandes vasos mediastínicos de calibre normal. Corazón de tamaño normal. Pericardio sin alteraciones. No se observan linfonodos mediastínicos mayores a 10 mm. No se observan lesiones óseas.

Impresión:
Bronquiectasias quísticas y cilíndricas bilaterales, algunas de ubicación central, lo que sugiere descartar aspergilosis alérgica. Nódulos pulmonares derechos, de naturaleza indeterminada.